TC de tórax
Antecedentes: Hernia hiatal gigante, anemia ferropénica en estudio.
Descripción de hallazgos: Vía aérea principal permeable, con muy pequeños nódulos parietales en la tráquea, posiblemente secreciones. No se observa focos de condensación ni nódulos pulmonares de aspecto sospechoso. Superficie pleural lisa, no se observa derrame. Grandes vasos del mediastino permeables y de calibre conservado. Corazón de tamaño normal, no se observa derrame pericárdico. No se identifica adenopatías. Ascenso al tórax de fondo y parte del cuerpo gástrico, junto con tejido adiposo, tanto con deslizamiento de la unión gastroesofágica, con un componente paraesofágico. Marcapasos en hemitórax anterior derecho, con extremo de electrodos en aurícula y ventrículo derechos. No se observa lesiones óseas destructivas.
Impresión: Gran hernia hiatal mixta, con fondo y cuerpo gástrico en el tórax.